Hallazgos:
Árbol traqueo-bronquial principal permeable. Engrosamiento de paredes bronquiales. Focos de relleno alveolar y componente en vidrio esmerilado de predomino en segmento apicoposterior del lóbulo superior izquierdo. Focos de relleno alveolar y atelectasia de los lóbulos inferiores. Algunos signos de congestión pulmonar, caracterizado por engrosamiento de septos interlobulillares, del intersticio axial y escasas áreas de vidrio esmerilado de distribución peribroncovascular. Moderado enfisema centrolobulillar, con predominio en lóbulos superiores. Defecto de llene en rama subsegmentaria posterior del LSD, adyacente se observa foco de condensación periférico hipodenso heterogéneo, triangular de base pleural. Derrame pleural moderado bilateral, de leve mayor cuantía a derecha. Corazón de tamaño aumentado. La relación VD/VI es menor a 1. Pericardio sin alteraciones. El tronco de la arteria pulmonar mide 30 mm, resto de grandes vasos mediastínicos de trayecto y calibre normales. Ateromatosis calcificada aórtica y coronaria. Adenopatías paratraqueales inferiores de 12 mm y retrocrurales derechas de 11 mm. Secuelas de fractura en sexto arco costal anterior y 7° arco costal posterior a derecha. Catéter yugular derecho con extremo distal en vena cava superior. Leve cantidad de líquido libre peritoneal. Aumento de densidad del tejido adiposo de la pared toracoabdominal y del mesenterio sugerente de edema.

Impresión:
Focos de relleno alveolar bilaterales que pueden corresponder a proceso inflamatorio - infeccioso. Signos de tromboembolismo pulmonar subsegmentario derecho, sin sobrecarga ventricular derecha. Foco de condensación del lóbulo superior derecho, que por sus características, puede corresponder a infarto pulmonar. Algunos signos de congestión pulmonar. Derrame pleural bilateral moderado. Enfisema pulmonar. Cardiomegalia. Adenopatías mediastínicas, inespecíficas. Leve ascitis.